TC de tórax

Descripción de hallazgos:
Vía aérea principal permeable, con algunas secreciones en el lumen de la tráquea. No se observa focos de condensación ni nódulos de carácter sospechoso. Leve engrosamiento septal liso de los lóbulos superiores, inespecífico y sin cambios. Algunos quistes pulmonares bilaterales, sin variaciones. Derrame pleural laminar derecho, menor que en examen previo. Grandes vasos mediastínicos permeables y de calibre normal. Corazón de tamaño normal. Leve derrame pericárdico. Nódulos tiroideos bilaterales, el izquierdo calcificado. Linfonodos mediastínicos paraesofágico izquierdo de hasta 11 mm. Pequeñas adenopatías axilares bilaterales, de menor tamaño (13 versus 19 mm). No se observa lesiones óseas destructivas.

Impresión diagnóstica:
Leve derrame pericárdico y derrame pleural laminar derecho. Disminución de tamaño de las adenopatías axilares y mediastínicas. Nódulos tiroideos. Resto sin cambios.